INFORME DE TC DE TÓRAX

DESCRIPCIÓN DE HALLAZGOS:
Examen técnicamente adecuado, con buena opacificación de la arteria pulmonar y sus ramas. Se observan múltiples defectos de llene endovasculares en el árbol arterial pulmonar compatibles con trombos, localizados en la arteria interlobar derecha e izquierda, ramas de los segmentos basales derechos, y de todo el lóbulo inferior izquierdo, rama del segmento posterior del lóbulo superior izquierdo, y rama del segmento lingular. Tronco de la arteria pulmonar de 32mm de diámetro. Relación VD/VI < 1, en rango normal. Grandes vasos mediastínicos sin alteraciones. Linfonodos mediastínicos de tamaño normal. Corazón de tamaño normal. Superficies pleurales y pericardio sin alteraciones. Árbol traqueo-bronquial principal permeable. Pulmones adecuadamente insuflados. Opacidad mal definida en vidrio esmerilado en el segmento basal anterior del lóbulo inferior izquierdo, de aspecto inespecífico. Pequeño nódulo en vidrio esmerilado de 3mm en el segmento anterior del lóbulo superior derecho. Esqueleto torácico sin lesiones.

IMPRESIÓN:
Extenso tromboembolismo pulmonar bilateral multisegmentario, asociado a algunos signos de hipertensión pulmonar. Pequeño nódulo en vidrio esmerilado en el segmento anterior del lóbulo superior derecho, inespecífico.